TC de tórax

Hallazgos:
Discreto aumento del engrosamiento pleural difuso a derecha y de la disminución de volumen de este pulmón. La lesión pulmonar derecha ha aumentado de tamaño, tanto el componente del lobulo superior como del lobulo inferior (no son lesiones medibles). Han aumentado de tamaño varios linfonodos en mediastino medio. Dos en la region aorto pulmonar de 10 mm de diámetro (median 6 y 4 mm). Dos paratraqueales derechos de 12 y 8 mm (medían 4 y 3 mm de diámetro respectivamente). Aumento de tamaño de linfonodo hiliar derecho. Mide 22 mm (medía 13 mm). Traquea y bronquios principales permeables. Pequeños nódulos pulmonares a izquierda, sin variaciones. Grandes vasos de configuración y calibre normal. Corazón de tamaño conservado. Linfonodos retrocrurales sin variaciones. Cateter de quimioterapia con su extremo distal en vena cava superior.

Impresión:
Aumento de tamaño de las lesiones pulmonares y de las adenopatías mediastinicas.